Tomografía computada de tórax

Descripción de hallazgos:
Árbol traqueobronquial principal permeable. Parénquima pulmonar insuflado, de volumen y arquitectura conservados, tenues opacidades en los lóbulos superiores centrolobulillares compatible con bronquiolitis celular. Nódulo parcialmente calcificado de 5 mm en el seno costofrénico derecho, de aspecto benigno y sin cambios (imagen 264). Superficies pleurales, pericardio sin alteraciones. Corazón nodular del y vasos mediastino de calibre y configuración normales. No observo derrame pleural ni pericárdico.

Impresión:
Sin evidencia de diseminación torácica.